Hallazgos: Post operada de laparotomía por evisceración el 29 de agosto, sospecha de complicación postoperatoria. Hallazgos. Vía aérea principal permeable, con secreciones en el lumen de la tráquea. No se observa focos de condensación. Opacidad pulmonar focal periférica de márgenes parcialmente definidos en el segmento apical del lóbulo superior derecho, de 12 mm. Atelectasia parcial de los lóbulos inferiores. Derrame pleural bilateral leve a moderado, mayor a derecha, sin signos de complicación. Grandes vasos mediastínicos permeables y de calibre normal. Placas de ateroma calcificadas parietales aórticas y en el origen de AC común izquierda. Tiroides aumentada de tamaño, con nódulos bilaterales. No se observaron adenopatías. Pequeña hernia hiatal por deslizamiento. Nódulo mamario de 15 mm izquierdo, con clips densos en la periferia. Acuñamiento del los cuerpos vertebrales T8-T9, con preservación del alineamiento del muro posterior vertebral.
Impresión: Derrame pleural bilateral mayor a derecha. Opacidad pulmonar focal del lóbulo superior derecho, de naturaleza indeterminada. Ateromatosis aórtica y de troncos supraaórticos. Bocio nodular. Fracturas vertebrales dorsales. Hernia hiatal.